Hallazgos:
Tráquea y bronquios principales permeables. Bronquiectasias cilíndricas bibasales sin variaciones. Se ha resuelto casi completamente el compromiso pulmonar multifocal antes descrito, sólo persiste muy fino retículo periférico basal posterior izquierdo con escasas bronquiolectasias por tracción. Atelectasias lineales del segmento basal posterior del LII y del anterior del LSD. Superficies pleurales sin alteraciones, sin derrame. Corazón de tamaño normal. No se observa derrame pericárdico. Calcificación pericárdica fina sin cambios. Grandes vasos de calibre y trayecto conservado. Adenopatía paratraqueal inferior derecha sin cambios. No se observa nuevas lesiones óseas traumáticas ni destructivas. Fracturas antiguas bilaterales conocidas y cambios degenerativos de la columna dorso - lumbar.

Impresión:
Resolución del compromiso alveolar multifocal conocido. Mínimas imágenes fibrosas pulmonares basales izquierdas. Resto sin variaciones.